INFORME DE TC DE TÓRAX

HALLAZGOS:
Árbol tráqueo-bronquial principal permeable. Moderado engrosamiento bilateral de paredes bronquiales e impactación mucosa periférica escasa. Aorta elongada, mide 39 mm. de diámetro en su porción ascendente y 34 mm en la descendente. Tronco de arteria pulmonar mide 40 mm. Calcificaciones parietales aorticas marginales. Arteria subclavia izquierda de inserción baja, y vena sc izquierda aberrante retroaortica. Opacidades bilaterales irregulares, parcheadas, en vidrio esmerilado, asociadas a engrosamientos septales, que predominan en lóbulos superiores, que han disminuido al comparar con examen anterior. No se observa derrame pleural. Linfonodos paratraqueales y prevasculares de hasta 14mm. Corazón de tamaño normal. Prótesis valvular aortica. Suturas de esternotomía sin signos de complicación.

IMPRESIÓN DIAGNÓSTICA:
Opacidades bilaterales en vidrio esmerilado y moderados signos inflamatorios bronquiales que han disminuido al comparar con estudio anterior Linfonodos mediastínicos aumentados de tamaño. Aumento de calibre de la arteria pulmonar sospechoso de hipertensión pulmonar. Ateromatosis aortica.